Hallazgos:
Árbol tráqueo-bronquial principal permeable. Pulmones bien insuflados. Densidades lineales apicales bilaterales de aspecto secuelar. Nódulo calcificado del segmento medial de lóbulo medio, sin variaciones. Ha desaparecido el nódulo con halo en vidrio esmerilado del segmento superior del lóbulo inferior izquierdo. Pequeños linfonodos de hasta 2 mm en cisura mayor derecha. No se observa derrame pleural. No se observa linfonodos mediastínicos aumentados de tamaño. Corazón de tamaño normal, sin derrame pericárdico. Grandes vasos mediastínicos de trayecto y calibre normal.

Impresión diagnóstica:
La desaparición del nódulo del lóbulo inferior izquierdo en el presente control, reafirma etiología inflamatorio-infeccioso. Resto del examen sin variaciones significativas.